Informe de TC de tórax
Descripción de hallazgos: Árbol traqueo-bronquial principal permeable. Cambios postquirúrgicos de lobectomía parcial del lóbulo inferior derecho . No se observa focos de condensación ni nódulos sospechosos. Tampoco se observan imágenes quísticas. No se observa derrame pleural. Corazón de tamaño normal. Pericardio sin alteraciones. Grandes vasos mediastínicos de calibre conservados. No se observan adenopatías mediastínicas. En el esqueleto torácico no se observan lesiones óseas destructivas. Fractura antigua de la sexta costilla derecha.
Impresión: Cambios postquirúrgicos de lobectomía parcial del lóbulo inferior derecho.